TC de tórax
Hallazgos: Vía aérea central permeable. No observo bronquiectasias. Parénquima pulmonar de volumen y arquitectura conservados. Tenues opacidades mal delimitada en vidro esmerilado hacia lóbulo inferior derecho, de aspecto inflamatorio, que no eran evidentes en estudio previo. Pequeño foco de fibrosis cortical localizada medial del lóbulo inferior derecho, de aspecto posicional y sin cambios significativos. Atelectasias subsegmentarias en segmento anterior de lóbulo superior derecho, y língula. Calcificación ateromatosa de la aorta torácica. Corazón de tamaño normal. No hay adenopatías mediastínicas. No observo derrames pleural, ni pericárdico.
Impresión: Focos de aspecto inflamatorio en lóbulo inferior derecho. Ateromatosis cálcica aortocoronaria. Resto sin cambios.